HALLAZGOS: Árbol traqueobronquial principal permeable. Engrosamiento leve de paredes bronquiales. Bandas atelectásicas basales. Parénquima pulmonar sin imágenes de condensación ni nódulos sospechosos. Leve aumento de atenuación en vidrio esmerilado, algunas de ubicación peribronquial y otros con tendencia a ocupar la regiones centrolobulillares de los lóbulos superiores y levemente difusa en los inferiores Nódulos calcificados pequeños, dos en el segmento basal lateral del LID y uno basal posterior del LII, benignos (Imagen 185, 221 y 236). Linfonodos de 8 mm en la cisura mayor izquierda. Superficies pleurales y pericardio sin alteraciones. Corazón de tamaño normal. Grandes vasos mediastínicos de trayecto y calibre normales. No se observa linfonodos mediastínicos aumentados de tamaño. No se aprecia lesiones óseas traumáticas ni destructivas.
IMPRESIÓN: Examen sin hallazgos sugerentes de una enfermedad neoplásica en el tórax. Tenue vidrio esmerilado bilateral que puede estar en contexto de de una reacción de hipersensibilidad.